Informe de TC de tórax

Hallazgos:
Traquea y vía aérea principal permeable. Focos de opacidad en vidrio esmerilado subsegmentario y perifericas, asociadas a opacidades reticulares, bronquiectasias y bronquielectasias por tracción, subpeurales, bilaterales. Nódulo pulmonar de 5 y 6 mm en relación a la cisura del lóbulo medio. Opacidad nodular de 6 mm en el segmento anterior del lóbulo superior izquierdo. No se observa derrame pleural o neumotórax. Corazón de tamaño normal. No se identifican adenopatías mediastínicas. Grandes vasos mediastínicos de trayecto y calibre conservados. No se observa derrame pericárdico. Hernia hiatal por deslizamiento.

Impresión:
Sin hallazgos sugerentes de vasculitis. Enfisema pulmonar. Opacidades pulmonares multifocales periféricas que plantean el diagnóstico diferencial entre neumonia viral y de neumonia organizada. Nódulos pulmonares derechos de naturaleza indeterminada. Hernia hiatal